Tomografía computada de tórax

Descripción de hallazgos:
Tubo traqueal bien posicionado. Engrosamiento bronquial difuso. Catéter venoso central subclavio izquierdo con extremo distal en vena cava superior. Alambres de esternotomía continuos, sin signos de dehiscencia. Enfisema pulmonar centrolobulillar y paraseptal moderado, mayor en las regiones superiores. Leve a moderado derrame pleural bilateral asociado a moderado neumotórax izquierdo. Atelectasia de ambos lóbulos inferiores, secundario a derrame pleural. Se observan 4 tubos de drenaje, ingresando en área subxifoidea, dos con extremo distal en mediastino y dos con extremo distal en campo pulmonar derecho e izquierdo respectivamente. Válvula protésica mitral. Calcificaciones parietales aórticas y coronarias. Placa de ateroma ulcerada en el origen de la arteria subclavia izquierda. Se observan numerosos linfonodos agrupados paratraqueales bajos bilaterales, no se observan adenopatías. En la pared anterior se observan leves cambios inflamatorio y escasa cantidad de gas en relación a la cicatriz quirúrgica Resto sin cambios.

Impresión:
Leve derrame pleural bilateral. Neumotórax moderado a izquierda. Atelectasia de ambos lóbulos inferiores. Enfisema pulmonar moderado centrolobulillar y paraseptal.